TC DE TÓRAX

DESCRIPCIÓN DE HALLAZGOS:
Tráquea y bronquios principales permeables. En el parénquima pulmonar no se observan nódulos, focos de condensación ni signos de enfermedad intersticial. Grandes vasos de configuración y calibre normal. Corazón de tamaño normal. Linfonodos hiliares y mediastínicos sin alteraciones. Superficies pleurales normales.

IMPRESIÓN DIAGNÓSTICA:
Examen sin hallazgos significativos.